TOMOGRAFÍA COMPUTADA DE TÓRAX
HALLAZGOS: Aorta y arteria pulmonar permeables, de calibre normal. Corazón de tamaño normal. No se observa derrame pericardico. No se observan adenopatías mediastínicas. Traquea y bronquios principales permeables. Leve neumotórax derecho, que ha aumentado al comparar con examen previo. Persisten opacidades parenquimatosas que pudiesen corresponder a focos de contusión pulmonar, asociado a algunas bandas atelectásicas basales derechas. Bulas en ambos lóbulos superiores. Leve derrame pleural derecho, con densidad de 2 UH Fracturas del aspecto posterolateral de la séptima y octava costillas derechas, sin desplazamiento de fragmentos.
IMPRESIÓN: Leve neumotórax y leve derrame pleural derechos, de mayor cuantía al comparar con examen previo. Persisten opacidades parenquimatosas que pudiesen corresponder a focos de contusión pulmonar, asociado a bandas atelectásicas basales derechas. Fractura de séptima y octava costillas derechas.